TC de tórax
Hallazgos: Aorta permeable y de calibre conservado. No se observa flap de disección, hematomas, pseudoaneurismas ni áreas de estenosis significativa. Pequeñas placas blandas de ateroma en la aorta descendente que determinan estenosis menor del 10 por ciento. Tronco pulmonar permeable y de calibre conservado. Superficies pleurales y pericardio sin alteraciones. Corazón de tamaño conservado. No se observan linfonodos mediastínicos e hiliares ni axilares aumentadas de tamaño. Tráquea y bronquios principales permeables. No se observan focos de condensación ni nódulos sospechosos. nódulo de 2 mm en el segmento anterior de lóbulo superior izquierdo (imagen 135). Nódulo de 2 mm calcificado localizado en el segmento basal lateral del lóbulo inferior izquierdo, benigno. Tenues opacidades en vidrio del lado en el aspecto posterior de lóbulos inferiores, de aspecto hipoventilatorio. No se observan lesiones óseas de aspecto agresivo.
Impresión: Sin evidencia de lesión aórtica aguda. Mínima ateromatosis aórtica.